Informe de TC de tórax

Hallazgos:
Tráquea y bronquios principales permeables, de calibre conservado. No se observan imágenes de condensación. Atelectasias subsegmentarias en segmentos basales bilaterales. Derrame pleural laminar a izquierda. Corazón de tamaño normal. Grandes vasos mediastínicos de calibre y trayecto normales. Pericardio normal. No se observan lesiones óseas traumáticas ni destructivas en el esqueleto óseo torácico evaluable.

Impresión:
Atelectásias subsegmentarias basales.